TC DE TÓRAX

HALLAZGOS:
Lesión tumoral parietal en aspecto posterolateral derecho de la unión gastroesofágica mide 25 mm de espesor aproximado (img 100). Nódulo en segmento lingular inferior mide 7 mm (imagen 86). Nódulo en el segmento apical del lóbulo superior derecho, mide 4 mm (imagen 25). No observo lesiones nuevas. Árbol traqueobronquial principal permeable. Opacidades pulmonares reticulares periféricas bilaterales, sin cambios. Superficies pleurales sin alteraciones. Corazón de tamaño conservado. Pericardio sin alteraciones. Sin adenopatias mediastinicas. Esqueleto torácico sin lesiones destructivas.

IMPRESIÓN:
Sin variaciones significativas.